INFORME DE TC DE TÓRAX
DESCRIPCIÓN DE HALLAZGOS: Árbol tráqueo-bronquial principal permeable. No se observa focos de condensación ni nódulos de aspecto sospechoso. Tenues opacidades reticulares subpleurales en zonas de declive, posiblemente hipoventilatorias. Superficies pleurales y pericardio sin alteraciones. Corazón de tamaño normal. Grandes vasos mediastínicos permeables y de calibre normal. Tronco de la arteria pulmonar de 24 mm de diámetro. No se observa linfonodos mediastínicos ni hiliares aumentados de tamaño. Esqueleto torácico sin lesiones destructivas evidentes.
IMPRESIÓN DIAGNÓSTICA: Estudio sin evidencia de diseminación en el tórax de primario conocido.